TC de tórax

Hallazgos:
Árbol traqueo-bronquial principal permeable. Leve engrosamiento bronquial bilateral. No se identifica imágenes de condensación. En el segmento apical del lóbulo superior derecho, subpleural, se identifica área quística de 33 x 18 mm en sus diámetros anteroposterior y transverso respectivamente, de bordes irregulares, sin engrosamientos parietales, impresiona algo retráctil. Otra imagen similar más pequeña apicoposterior en el lóbulo superior izquierdo. Dos nódulos de 4 mm en el segmento basal lateral y basal medial del lóbulo inferior derecho (imágenes 211 y 175 respectivamente). Superficie pleural y pericardio sin alteraciones. Corazón de tamaño normal. Grandes vasos mediastínicos de calibre y trayecto conservados. Ateromatosis predominantemente hipodensa del arco aórtico y de la aorta descendente, con placas de superficie irregular en la aorta descendente. No se identifica linfonodos mediastínicos aumentados de tamaño. Esqueleto torácico sin lesiones óseas traumáticas ni destructivas. Espondilosis dorsal multisegmentaria.

Impresión diagnóstica:
Lesión quística apical derecha, inespecífica, se sugiere control. Nódulos pulmonares derechos, de aspecto indeterminado. Ateromatosis aórtica.